Hallazgos: No observo adenopatías mediastínicas, corazón a nivel y grandes vasos de calibre y trayecto normales. No hay derrame pleural ni pericárdico. No se reconoce nódulos pulmonares. No hay lesiones óseas sospechosas.
Impresión diagnóstica: Sin evidencias de diseminación torácica.